Hallazgos: Contraste adecuado de la arteria pulmonar y sus ramas, artefacto por movimiento respiratorio, mayor en las bases. No se observaron defectos de llenado compatibles con trombos. Tronco de la arteria pulmonar dilatado, mide 33 mm. Corazón de tamaño normal, mínimo derrame pericárdico. Calcificaciones coronarias. Aorta permeable y de calibre normal, con algunas placas de ateroma parietales. No se observa derrame pleural. Linfonodos subcarinales e hiliares derechos levemente aumentados de tamaño. Vía aérea principal permeable. Extenso vidrio esmerilado bilateral asociado a engrosamiento septal, constituyendo un patrón en "empedrado", que compromete todos los lóbulos pulmonares, impresiona menos del 25% del parénquima pulmonar respetado, asociado focos de condensación periféricos y principalmente en los lóbulos inferiores. No se observan lesiones óseas de carácter agresivo. Focos escleróticos costales derechos, posiblemente focos de enostosis.
Impresión: Sin evidencias de tromboembolismo pulmonar. Extensa neumonía multifocal, con patrón altamente sugerente de covid 19. Dilatación de la arteria pulmonar. Ateromatosis aortocoronaria. Mínimo derrame pericárdico.